ANTECEDENTES CLÍNICOS:
Síndrome febril sin foco.

HALLAZGOS:
Tráquea y bronquios principales permeables. No se identifican focos de condensación. No se observan nódulos pulmonares de aspecto sospechoso. Algunos nódulos pericisurales derechos de morfología poligonal, con aspecto de linfonodos intrapulmonares. Nódulo calcificado derecho, benigno. Corazón de tamaño normal. Pericardio fino, sin derrame. No se observa derrame pleural. Grandes vasos mediastínicos de calibre y trayecto conservados. No se identifican linfonodos mediastínicos aumentados de tamaño. Esqueleto torácico sin lesiones agresivas evidentes.

IMPRESIÓN:
Examen sin hallazgos patológicos significativos.